HALLAZGOS:
Tráquea y bronquios principales permeables. Grandes vasos mediastínicos de trayecto y calibre normales. No se observa hematoma mediastínico. No se observa neumotórax ni derrame pleural. Pequeña bulas intraparenquimatosas aisladas en LM y lóbulo inferior derecho. Corazón de tamaño normal. Pericardio fino. Imagen sospechosa de fractura de la unión condrocostal anterior de la quinta costilla izquierda.